Descripción de hallazgos:
Árbol traqueo-bronquial principal permeable. No se observa imágenes de condensación. No se observa nódulos sospechosos. Superficies pleurales y pericardio sin alteraciones. Corazón de tamaño normal. Grandes vasos mediastínicos de trayecto y calibre normales. Aorta ascendente mide 41 mm de diámetro. Ateromatosis calcificada aórtica y coronaria. No se observa linfonodos mediastínicos aumentados de tamaño. Esqueleto torácico sin lesiones infiltrativas ni destructivas evidentes. Pequeños nódulos tiroideos hipodensos bilaterales. Hernia hiatal por deslizamiento.

Impresión:
Examen sin hallazgos de diseminación intratorácica de primario conocido. Leve dilatación de aorta ascendente. Ateromatosis aorto-coronaria. Pequeños nódulos tiroideos bilaterales. Pequeña hernia hiatal.